Hallazgos: Árbol traqueo-bronquial principal permeable. Pulmones hipoinsuflados, sin imágenes de condensación ni nódulos sospechosos. Engrosamiento del intersticio axial y periférico, asociado a algunas áreas de vidrio esmerilado, de predominio peribroncovascular. Superficies pleurales y pericardio sin alteraciones. Corazón de tamaño normal. Grandes vasos mediastínicos de trayecto y calibre normales. No se observan linfonodos mediastínicos aumentados de tamaño. Esqueleto torácico sin lesiones traumáticas ni infiltrativas evidentes. Hernia hiatal por deslizamiento. Incidentalmente se observa severa ascitis y esplenomegalia de hasta 14 cm.
Impresión: Signos de edema pulmonar. Pequeña hernia hiatal.